HALLAZGOS:
Examen realizado en espiración, lo que acentúa los hallazgos pulmonares. Tráquea y bronquios principales de calibre normal. Persisten múltiples bronquiectasias y cambios fibróticos en lóbulo medio y en ambos lóbulos inferiores mayor a derecha. Persiste el extenso vidrio esmerilado pulmonar bilateral y atenuación en mosaico bilateral, sin variación. Ascenso del diafragma de predominio a derecha, sin cambios. No se han agregado áreas de condensación ni lesiones nodulares pulmonares. Corazón de tamaño normal, con leve prominencia del VD. Arteria pulmonar de 27 mm. Discreta elongación de ramas arteriales. Aorta de calibre y trayecto normales. Múltiples linfonodos mediastínicos sin variación. Esófago sin cambios. Pared del tórax sin lesiones. No se han agregado lesiones óseas. Fractura con acuñamiento anterior del cuerpo vertebral de T6 no visible en estudio previo, con esclerosis de plataforma vertebral superior, sin compromiso muro posterior. Osteopenia difusa.

IMPRESIÓN:
Enfermedad pulmonar intersticial fibrosante bilateral, que no ha variado significativamente respecto del control tomográfico previo. Ascenso diafragmático mayor derecha, sin cambios. Se ha agregado fractura por insuficiencia con acuñamiento anterior del cuerpo vertebral de T6. Resto sin cambios.